Hallazgos:
No se observa colecciones en la zona de cirugía en columna dorsal, sin embargo, la calidad de la imagen está limitada por la presencia de artefacto por elemento metálico secundario a artrodesis dorsolumbar. Vía aérea tráqueo-bronquial permeable. Se observan algunas secciones en la tráquea adyacente a la carina. Se aprecian algunas bronquiectasias varicosas aisladas . No se observa focos de condensación ni nódulos. Derrame pleural laminar bilateral. Atelectasia parcial de ambos lóbulos inferiores. Pericardio sin alteraciones. Corazón de tamaño normal. Grandes vasos mediastínicos de calibre conservado. El tronco de la arteria pulmonar mide 27 m. No identifico linfonodos mediastínicos aumentados de tamaño.

Impresión:
Derrame pleural bilateral laminar. Atelectasia parcial de ambos lóbulos inferiores. Sin evidencia de colección en zona quirurgica.